TC de tórax

Hallazgos:
Árbol traqueo bronquial principal permeable. Grandes vasos mediastínicos de trayecto y calibre normal, con ateromatosis cálcica aórtica y de válvula aórtica. Enfisema pulmonar de predominio centrolobulillar. Pulmones bien insuflados, sin imágenes de condensación junto a pequeños nódulos pulmonares. Pequeños nódulos pulmonares en ambos lóbulos inferiores calcificados sin variaciones. Nódulo en el cuarto espacio intercostal izquierdo sin variación. En el lóbulo inferior derecho se observa un nódulo de base pleural de 6 mm, compatible con linfonodo intrapulmonar. No se observa linfonodos mediastínicos aumentados de tamaño. Corazón de tamaño normal.

Impresión:
Control de tumor renal operado sin cambios significativos respecto a estudio previo.